HALLAZGOS: Árbol traqueo bronquial principal permeable. Pequeño traqueocele posterior, no complicado. Enfisema paraseptal mínimo en lóbulo superior izquierdo. No se observan focos de condensación. Nódulo de densidad mixta mal definido de 5 mm, en segmento superior del lóbulo inferior derecho (imagen 152). Pequeño nódulo parcialmente calcificado en segmento basal posterior del lóbulo inferior derecho y otros dos subpleurales en lóbulo superior izquierdo. Superficies pleurales y pericardio sin alteraciones. Corazón de tamaño normal. Grandes vasos mediastínicos de trayecto y calibre normales. La arteria vertebral izquierda nace desde el cayado aórtico como variante anatómica. Linfonodos mediastínicos e hiliares bilaterales menores de 10 mm. No se observan lesiones infiltrativas evidentes en esqueleto torácico. Lesiones hepáticas ya conocidas en estudio previo (RM hepatoespecífica del 29 de julio de 2020), la mayor en lóbulo derecho de 60 mm.
IMPRESIÓN DIAGNÓSTICA: Pequeño nódulo pulmonar en lóbulo inferior derecho, de naturaleza indeterminada. Leve enfisema pulmonar.